DESCRIPCIÓN DE HALLAZGOS:
Árbol traqueo-bronquial principal permeable. Pulmones adecuadamente insuflados, sin imágenes de condensación ni nódulos. Áreas en vidrio esmerilado en ambas bases posiblemente hipoventilatorios. Superficies pleurales y pericardio sin alteraciones. Corazón de tamaño normal. Grandes vasos mediastínicos de trayecto y calibre normales. La aorta ascendente mide 28 mm y la descendente 21 mm. El tronco de la arteria pulmonar mide 18 mm. No se observan linfonodos mediastínicos aumentados de tamaño. Esqueleto torácico sin lesiones.

IMPRESIÓN:
Examen sin hallazgos patológicos.